HALLAZGOS: Estudio técnicamente adecuado, con buena opacificación de la arteria pulmonar y sus ramas. No se identifican defectos endoluminales en el árbol arterial pulmonar sugerentes de trombo. El tronco de la arteria pulmonar mide 35 mm. Corazón de tamaño conservado, con relación VD / VI menor a 1. Pequeña calcificación del anillo valvular mitral. Dilatación de la aorta ascendente, mide hasta 40 mm. Calcificaciones parietales aórticas y de troncos supraaórticos. No se observa derrame pleural. Pericardio sin alteraciones. Árbol tráqueo bronquial principal permeable. No se identifican imágenes de condensación ni nódulos de aspecto sospechoso. Atelectasias subsegmentarias bibasales. No se observan linfonodos mediastínicos aumentados de tamaño. Esqueleto torácico sin lesiones óseas de aspecto agresivo. Pequeña calcificación en el lóbulo tiroideo derecho.
IMPRESIÓN: Estudio sin evidencias de tromboembolismo pulmonar. Dilatación del tronco de la arteria pulmonar y de aorta ascendente. Ateromatosis de aorta.